Hallazgos: Vía aérea principal permeable. Pulmones disminuidos de volumen. No se observa imágenes de condensación. Opacidades pulmonares en vidrio esmerilado bilaterales, de distribución en parche, periféricas y peribroncovasculares, asociadas a fino retículo y a extensas bronquiectasias y bronquiolectasias por tracción, sin un claro gradiente craneocaudal, con algunos focos de panalización. Se asocia a lobulillos hiperlúcidos en al menos dos lóbulos. Escasas imágenes de enfisema paraseptal en lóbulos superiores. No se observa derrame pleural ni neumotórax. Grandes vasos mediastínicos de calibre conservado, con algunas placas de ateroma parietales aórticas. Corazón de tamaño normal. Calcificaciones en el anillo valvular aórtico y en arterias coronarias. Linfonodos mediastínicos aumentados de tamaño hasta 13 mm. Imagen focal hepática derecha hipodensa de 10 mm. Quistes renales bilateales, el mnayor de 30 mm a izquierda.
Impresión: Enfermedad pulmonar difusa con extensa fibrosis (patrón inconsistente con UIP). Ateromatosis cálcica aórtica y de arterias coronarias.